Tomografía computada de tórax

Hallazgos:
Vía aérea central permeable. Derrame pleural izquierdo severo, con algunas zonas de discreta mayor densidad, que puede corresponder a escaso contenido hemático. Este derrame determina atelectasia completa del lóbulo inferior y de parte del lóbulo superior a izquierda. Neumotórax laminar izquierdo. Leve derrame pleural derecho y atelectasia parcial del lóbulo inferior derecho. Grandes vasos mediastínicos permeables y de calibre conservado. Corazón de tamaño normal. Prótesis valvular aórtica. Leve derrame pericárdico. No se identifica adenopatías mediastínicas. Leve neumomediastino y leve enfisema de partes blandas de la pared torácica anterior. Tiroides heterogénea, con pequeños nódulos hipodensos bilaterales. Catéter yugular derecho con extremo distal en vena cava superior. No se observa lesiones óseas infiltrativas. Alambres de esternotomía bien alineados. Electrodos epicárdicos.

Impresión:
Severo derrame pleural izquierdo. Leve derrame pleural derecho y leve derrame pericárdico. Neumotórax laminar izquierdo, neumomediastino y enfisema de partes blandas torácico leves. Nódulos tiroideos.